Informe de TC de tórax
Hallazgos: Se compara con tomografía computada previa del 24.05.2010. Se identifica varios nodulos pulmonares pequeños (al menos 11), el mayor de ellos ubicado en el segmento basal anterior del lobulo inferior derecho, de 7 mm de diámetro. No han variado de tamaño. Árbol tráqueo-bronquial principal permeable. Discreta dilatación de la aorta ascendente, sin cambios. Escasas placas calcificadas en las paredes aorticas y en arterias coronarias. No se observa derrame pleural. No se observa linfonodos mediastínicos aumentados de tamaño. Corazón de tamaño normal.
Impresión: Nodulos pulmonares bilaterales, de naturaleza indeterminada, sin cambios. Ateromatosis calcica aortica y coronaria. Dilatación aorta ascendente.